Informe de TC de tórax

Descripción de hallazgos:
Vía área traqueo bronquial permeable. Múltiples imágenes nodulares observadas en exámenes previos, con bordes irregulares. La mayor de ellas ubicada en segmento basal lateral del LID de 25 mm, de mayor tamaño respecto a la comparación. Superficies pleurales y pericárdicas sin alteraciones. Corazón de tamaño normal con calcificación de arterias coronarias. Grandes vasos mediastínicos de trayecto normal. El tronco de la arteria pulmonar mide 25 mm. y la aorta ascendente mide 33 mm. Aorta descendente con placas irregulares en su lumen. Adenopatía subaortica de 7 mm. Cambios degenerativos de columna torácica.

Impresión:
Múltiples nódulos pulmonares con aumento de tamaño respecto a exámenes previos. Ateromatosis Coronaria. Placa intraluminal en aorta descendente.